Informe de TC de tórax

Antecedentes clínicos:
Cáncer de colon en quimioterapia. Se compara con examen de julio de 2015.

Descripción de hallazgos:
Vía aérea principal permeable. No se observa focos de condensación. Persisten pequeños nódulos de 3 mm en el LSD en el segmento apical (imagen 43) y en el segmento apicoposterior del LSI (imagen 17), que no han variado respecto a examen previo. No han aparecido nuevos nódulos. Imágenes aisladas de enfisema paraseptal en lóbulos superiores. Banda parenquimatosa en el LM de aspecto residual. No se observa derrame pleural. Grandes vasos mediastínicos permeables, con placas de ateroma mixtas parietales aórticas y en troncos supraaórticos. Corazón algo aumentado de tamaño. Calcificaciones en plano valvular mitral. Linfonodos mediastínicos menores de 10 mm. Linfonodo paracardíaco derecho de 4 mm, sin cambios. Nódulos hipodensos tiroideos izquierdos, el mayor de 8 mm, sin variaciones significativas. Reservorio subcutáneo pectoral izquierdo con catéter con extremo distal en aurícula derecha. Esqueleto torácico sin lesiones destructivas.

Impresión:
Pequeños nódulos pulmonares bilaterales estables en tamaño. Resto del estudio sin cambios significativos.